TC de tórax

Hallazgos:
Árbol traqueo-bronquial principal permeable. Pulmones sin imágenes de condensaciones. Nódulo sólido de 4 mm en segmento posterior del LSD (imagen 68). Imagen nodular de 3 mm en segmento anterior del LSD (imagen 125) Densidad nodular de márgenes irregulares y poco definidos de 7 mm en segmento basal posterior del LID (imagen 233). Nódulo sólido de 3 mm en segmento superior del LII (imagen 141) Superficies pleurales y pericardio sin alteraciones. Corazón de tamaño normal. Grandes vasos mediastínicos de trayecto y calibre normales. Origen aberrante de arteria subclavia derecha. Calcificaciones parietales de arco aórtico y origen de la subclavia derecha. No se observan linfonodos mediastínicos aumentados de tamaño. Imagen hipodensa de 5 mm en cuerpo vertebral de T11, inespecífica. Leve espondilosis dorsal. Lesión focal hipodensa en lóbulo hepático derecho de 42 mm, con realce periférico.

Impresión:
Nódulos pulmonares de naturaleza indeterminada. Lesión focal hepática con aspecto de una lesión secundaria.